Hallazgos:
Tráquea y bronquios principales permeables. Pulmones poco insuflados, atelectasia pasiva en ambas bases. En la región lateral del campo pulmonar derecho persiste una opacidad periférica de base pleural de aproximadamente 24 mm, que presenta pequeñas imágenes aéreas en su espesor, compatible con infarto pulmonar, de similar tamaño. Persisten defectoS netos parcialmente oclusivos compatible con tromboembolismo en la rama del lóbulo inferior derecho. No observo dilatación de VD. Derrame pleural bilateral de escasa cuantía. Marcapasos por torácica superior izquierda, electrodo en la orejuela y región apical del VD. Aorta torácica de calibre normal, con calcificación moderada del arco. Vía venosa yugular derecha con extremo distal en vena cava superior. Corazón de tamaño normal. No hay derrame pericárdico.

Impresión:
Tromboembolismo pulmonar asociado a infarto pulmonar del lóbulo inferior derecho en evolución. Mínimo derrame pleural bilateral. Ateroma del arco aórtico, no complicado.